Descripción de hallazgos: Árbol tráqueo-bronquial principal permeable. Pulmones adecuadamente insuflados, no se observa imágenes de condensación ni de nódulos. Escasos fenómenos hipoventilatorios en ambas bases. Leve dilatación bronquial cilíndrica en segmento posterior del lóbulo inferior izquierdo y medial en el inferior derecho. No se observa derrame pleural ni evidencia de neumotórax. Corazón de tamaño normal, no se observa derrame pericárdico. Grandes vasos mediastínicos de calibre y trayecto conservado. No se observa linfonodos mediastínicos aumentados de tamaño. En el hemitórax derecho en el espesor del tejido celular subcutáneo se identifica una masa con densidad de partes blandas de 33 mm de diámetro máximo en la región retroareolar derecha, que se apoya sobre el plano muscular. Fracturas costales derechas consolidadas.
Impresión: Masa en la región retroareolar derecha que corresponde al diagnóstico de referencia. Bronquiectasias basales.